Informe de TC de tórax

Hallazgos:
Árbol tráqueo-bronquial principal permeable. Grandes vasos mediastínicos de trayecto y calibre normal. Calcificaciones parietales en el arco aortico. Nódulos calcificados en el lobulo inferior izquierdo, el mayor de 7 mm de diámetro. Nódulo calcificado de 2 mm en el lobulo superior derecho. No se observa derrame pleural. No se observa linfonodos mediastínicos aumentados de tamaño. Corazón de tamaño normal.

Impresión:
Sin evidencias de diseminación intratoracica de su enfermedad de base. Nódulos pulmonares calcificados de aspecto benigno.